TC de tórax

Hallazgos:
Árbol traqueo-bronquial principal permeable. Bandas parenquimatosas de aspecto fibrocicatricial apicoposterior izquierda y en el lóbulo inferior derecho. No se observan focos de condensación ni nódulos sospechosos Superficies pleurales y pericardio sin alteraciones. Corazón de tamaño normal. Dilatación del tronco de la arteria pulmonar, mide 31 mm de diámetro. Resto de los grandes vasos mediastínicos de trayecto y calibre normales. Catéter venoso de inserción periférica derecha con extremo distal en unión cavo-atrial. No se observan linfonodos mediastínicos ni axilares aumentados de tamaño. Nódulo redondeado mamario derecho de 23 mm. Nódulos tiroideos bilaterales hipodensos de hasta 7 mm. Esqueleto torácico sin lesiones infiltrativas. Vertebroplastía cementada de los cuerpos vertebrales T8 a L3, con tornillos transpeduculares izquierdos en T10 y T11. Se observa material denso extendiéndose a través de algunas venas intercostales hacia la vena ácigos, y pequeños fragmentos también en la región apical del VD y algunas ramas periféricas arteriales pulmonares para lóbulo superior derecho, lóbulo medio y ambos lóbulos inferiores.

Impresión:
Sin evidencia de diseminación torácica. Tromboembolismo pulmonar de aspecto embólico por material cementado subsegmentario bilateral, así como en VD, venas intercostales y ácigos. Leve dilatación del tronco de la arteria pulmonar. Bandas parenquimatosas fibrocicatriciales en lóbulo inferior derecho y superior izquierdo. Nódulos tiroideos bilaterales. Nódulo mamario derecho.